TC de tórax
Hallazgos: Estudio torácico sin evidencia de diseminación de primario conocido. Enfisema pulmonar. Ateromatosis aórtica y de vasos supraaórticos.